Tomografía computada de tórax

Descripción de hallazgos:
Árbol traqueo-bronquial principal permeable. Paredes bronquiales engrosadas en forma bilateral. Enfisema paraseptal y centrolobulillar que predomina en lóbulos superiores, con bulas de hasta 48 mm. Condensación casi completa de lóbulo medio con focos aéreos irregulares en su espesor que sugieren necrosis. Foco de condensación periférico en segmento lingular inferior. No se observan nódulos. Leve derrame pleural derecho. Grandes vasos mediastínicos sin alteraciones. Tronco de arteria pulmonar mide 28 mm, la aorta ascendente 34 mm. y descendente 28 mm. Calcificaciones parietales aórticas, coronarias y de troncos supraaorticos No se observa linfonodos mediastínicos aumentados de tamaño. Corazón de tamaño normal Esqueleto torácico sin lesiones. Vía venosa bien situada.

Impresión:
Signos de neumonía necrotizante en el lóbulo medio asociado a un pequeño foco de condensación en la língula. Su característica no es típica de aspergilosis. Leve derrame pleural derecho. Enfisema pulmonar. Ateromatosis calcica aortica, de troncos supraaorticos y arterias coronarias.